TC de tórax

Descripción de hallazgos:
Se logra adecuado contraste a nivel de arteria pulmonar y ramas segmentarias. No se observan defectos de llene sugerentes de trombos. Arteria pulmonar a nivel de la bifurcación de calibre normal, mide 28 mm. de diámetro. Corazón aumentado de tamaño, sin desviación de septo y con relación VD/VI menor a 1. Árbol tráqueo-bronquial principal permeable. Grandes vasos mediastínicos de trayecto y calibre normal. Pulmones regularmente insuflados, sin nódulos. Engrosamientos interlobulillares en ápices pulmonares. Foco de consolidación basal izquierdo, asociado a leve derrame pleural ipsilateral Derrame pleural laminar derecho. Bandas atelectásicas bibasales. No se observa linfonodos mediastínicos aumentados de tamaño. Extenso neumoperitoneo.

Impresión diagnóstica:
Examen negativo para tromboembolismo pulmonar. Signos de edema insterticial. Foco de consolidación basal izquierdo, asociado a leve derrame pleural ipsilateral Extenso neumoperitoneo.